TOMOGRAFÍA COMPUTADA DE TÓRAX
HALLAZGOS: Árbol traqueo-bronquial principal permeable. Persiste leve engrosamiento difuso de los bronquios del LM y los segmentos apical y posterior del LSD. Signos de resección en cuña del LSD. Atelectasia-condensación en segmentos anterior y posterior del LSD, que impresiona de menor extensión que en examen previo. Banda densa basal izquierda, sugerente de atelectasia subsegmentaria. Los nódulos descritos en examen previo ubicados en el segmento lateral del LM, segmento posterior del LID y segmento lateral del lóbulo inferior izquierdo no presentan cambios en su tamaño. No han aparecido nuevos nódulos. No se observa derrame pleural ni zonas de engrosamiento focal de la pleura. Derrame pericárdico leve, que muestra un aumento respecto al examen anterior. Reservorio de quimioterapia de ubicación subpectoral derecha con su extremo distal en vena cava superior. Persisten adenopatías axilares derechas, sin cambios significativos respecto a examen previo. No se identifican linfonodos mayores a 10 mm a nivel del mediastino. No se observan lesiones óseas destructivas ni infiltrativas.
IMPRESIÓN DIAGNÓSTICA: Nódulos pulmonares bilaterales sin cambios significativos respecto a examen previo. Derrame pericárdico leve, de discreta mayor cuantía. Cambios post quirúrgicos apicales derechos según lo descrito.